Tomografía computada de tórax
Descripción de hallazgos: Aorta torácica con cambios ateromatosos que comprometen principalmente el cayado y aorta descendente. Las medidas de la aorta son las siguientes: · Raíz aórtica: 3,9 cm. · Aorta ascendente: 3,6 cm. · Cayado aórtico: 3,2 cm. · Aorta descendente: 3,2 cm. Troncos supraaórticos permeables y de calibre conservado. El tronco de la arteria pulmonar mide 29 mm. Corazón aumentado de tamaño a expensas principalmente de las aurículas. Disminución del grosor del VI en la pared inferolateral que puede ser secundario a una lesión isquémica. No se observan trombos intracavitarios. Pericardio normal. No se observan adenopatías hiliares o mediastínicas. Tráquea y bronquios permeables, de calibre conservado. Enfisema pulmonar de predominio centrolobulillar mayor en los lóbulos superiores. Leves cambios fibrosos basales bilaterales caracterizados por opacidades lineales y panalización. No se observa derrame pleural.
Impresión diagnóstica: Ateroesclerosis aórtica. Cardiomegalia. Enfisema pulmonar asociado a fibrosis basal.